INFORME DE TC DE TÓRAX
DESCRIPCIÓN DE HALLAZGOS: Árbol traqueo-bronquial principal permeable. Contenido bronquial denso en el segmento superior del lóbulo inferior derecho. No se observa focos de condensación. Nódulos sólidos en el lóbulo superior izquierdo (imágenes 95 y 118) sin variaciones significativas respecto a estudio previo. No han aparecido nuevos nódulos. Bronquiectasia y atelectasia segmentaria medial del lóbulo medio. Trazas de enfisema centrolobulillar y enfisema paraseptal bilateralcon predominio en los lóbulos superiores. Leve derrame pleural derecho que no estaba presente en el estudio anterior. No se observa derrame pleural a izquierda. Corazón de tamaño normal. Superficie pericárdica sin alteraciones. Grandes vasos mediastínicos de trayecto y calibre conservados. No se observan adenopatías mediastínicas. No se observan lesiones óseas destructivas.
IMPRESIÓN: Leve derrame pleural derecho. Pequeños nódulos sólidos sin variaciones significativas respecto a estudio previo. Bronquiectasias y atelectasia subsegmentaria medial del lóbulo medio. Enfisema centrolobulillar y paraseptal en lóbulos superiores.